INFORME DE TC DE TÓRAX

HALLAZGOS:
Examen limitado por artefacto de movimiento respiratorio. Se logra opacificación de la arteria pulmonar hasta el nivel segmentario, la cual es de calibre normal a nivel de su tronco principal. Hasta el nivel segmentario no se observan imágenes endoluminales sugerentes de trombos. Grandes vasos mediastínicos de configuración habitual. Algunos linfonodos mediastínicos, de tamaño dentro de límite normal. Árbol traqueo bronquial principal de calibre normal y permeable. Pulmones hipoinsuflados, lo que limita la evaluación del parénquima. No se observa focos de condensación pulmonar. No hay evidencia de derrame pleural ni neumotórax. Corazón aumentado de tamaño en forma global, sin evidencia de derrame pericárdico. Incidentalmente se observa imágenes hipodensas hepáticas de hasta 11 mm. Imágenes hipodensas en pociones visibles ambos riñones, la mayor de 39mm a derecha. Calcificaciones parietales aórticas.

IMPRESIÓN:
Examen negativo para tromboembolismo pulmonar hasta el nivel segmentario. Evaluación limitada del parénquima pulmonar. Cardiomegalia global. Imágenes hipodensas hepáticas y renales. Si se estima pertinente, se sugiere estudiar dirigidamente.